TC DE TÓRAX

HALLAZGOS:
La serie radiológica demuestra un leve aumento de tamaño de la adenopatía subcarinal que actualmente mide 4 cm., una adenopatía hiliar derecha que mide 1,8 cm. y previamente en Abril del 2010 medía 1,4; y adenopatías que se han hecho evidentes en la cisura mayor derecha, la mayor de ellas de 9 mm. Los nódulos pulmonares permanecen estables, sin variaciones. Infiltrado reticular posterior periférico no presenta variaciones. No se observan focos de condensación. Grandes vasos y corazón de configuración y calibre normales, sin cambios. Vía venosa con extremo en vena cava.

IMPRESIÓN:
Leve aumento de tamaño de adenopatía subcarinal, hiliar derecha y en la cisura mayor derecha al comparar con estudios previos. Resto del examen sin variaciones.